TC de tórax

Antecedente clínico: Falla renal. Obs Singulto en estudio. Obs insuficiencia cardíaca. Síndrome febril. Elevado. Tráquea y bronquios permeables. Enfisema pulmonar de predominio paraseptal mayor las regiones superiores. No se observan focos de condensación ni nódulos sospechosos. Signos de enfermedad pulmonar intersticial caracterizado por opacidades lineales irregulares de predominio subpleural y panalización en la regiones basales. No se observa derrame pleural. Extensa ateromatosis aórtica. Dilatación de aorta descendente con un diámetro de hasta 52 mm. Calcificaciones en arterias coronarias. Corazón de tamaño normal. No se observan adenopatías hiliares o mediastínicas. Linfonodos mediastínicos calcificados. Linfonodos cervicales inferiores y axilares normales. Estructura ósea sin lesiones destructivas o infiltrativas.

Impresión:
Enfisema pulmonar asociado fibrosis basal. Aneurisma de aorta descendente. Aterosclerosis aórtica y coronaria.